TOMOGRAFÍA COMPUTADA DE TÓRAX
HALLAZGOS: Arbol traqueo bronquial principal permeable. Nódulo no calcificado de 8 mm en el segmento apical del lóbulo superior derecho, sin cambios. Nódulo no calcificado de 3 mm en el segmento basal lateral izquierdo, sin cambios. Nódulo no calcificado de 4 mm en el segmento lingular superior, sin variaciones. Pequeños nodulos calcificados en ambos pulmones, de aspecto benigno. Opacidades intersticiales periféricas de ambos lóbulos inferiores sin variaciones. No se observan focos de condensación. Corazón de tamaño normal. Calcificaciones valvulares mitral y aórtica. Calcificaciones coronarias. Ateromatosis cálcica aórtica. Linfonodos mediastínicos calcificados de aspecto secuelar. No se observa derrame pericárdico, derrame pleural ni neumotórax. Tiroides aumentado de tamaño, sin cambios. Disminución de densidad tomográfica del hígado en forma difusa.
IMPRESIÓN DIAGNÓSTICA: Nódulos pulmonares bilaterales sin cambios. Ateromatosis cálcica aórtica y coronaria Esteatosis hepática difusa.